Tomografía computada de tórax

Hallazgos:
Aorta torácica de calibre conservado, sin imágenes parietales espontáneamente densas ni flap de disección. Leve engrosamiento parietal de la aorta desde su porción ascendente distal hasta el segmento infrarrenal, así como del origen de los troncos supraaórticos, con extensión a la arteria carótida común izquierda. El mayor compromiso se observa a nivel del arco aórtico y aorta abdominal infrarrenal. Origen de los troncos supraaórticos, tronco celiaco, arterias mesentéricas superior e inferior y arterias renales permeables y de calibre normal. Clips metálicos en relación a la arterias carótidas a derecha. Discreto aumento de densidad del tejido adiposo mediastínico y del retroperitoneo infrarrenal. Las medidas de la aorta son: · Plano valvular: 24 mm. · Región sinusal: 32 mm. · Unión sinotubular: 29 mm. · Aorta ascendente: 31 mm. · Aorta descendente: 22 mm. · Aorta abdominal (tronco celíaco): 21 mm · Aorta abdominal (AMS): 19 mm · Aorta abdominal (arterias renales): 15 mm · Aorta abdominal (infrarenal)_ 14 mm Tronco de la arteria pulmonar de calibre normal, mide 26 mm. Corazón de tamaño normal. Linfonodos mediastínicos e hiliares de tamaño normal. Leve aumento de tamaño de linfonodos retroperitoneales. Vía aérea principal permeable. No se observan imágenes de condensación. Densidades lineales irregulares asociadas a algunos signos de disminución de volumen y leve retracción pleural en el lóbulo superior derecho, de aspecto residual. Atelectasias subsegmentarias en el lóbulo inferior izquierdo. Nódulo pulmonar de 3 mm en el segmento apicoposterior del lóbulo superior izquierdo. No se observa derrame pleural ni neumotórax. Bazo aumentado de tamaño, mide 13.9 cm en diámetro coronal. Asimetría del tamaño renal en los cortes visibles del abdomen, con riñón derecho de mayor tamaño.

Impresión:
Hallazgos compatibles con arteritis de aorta toracoabdominal y de troncos supraaórticos según lo descrito. Pequeño nódulo pulmonar izquierdo de naturaleza indeterminada. Linfonodos retroperitoneales levemente aumentados de tamaño. Esplenomegalia. Asimetría en tamaño renal con riñón derecho de mayor tamaño.